TC de tórax
Descripción de hallazgos: Árbol traqueo bronquial permeable. No se observa foco de condensación. Pequeños nodulos solidos de 3 mm (3) en el lóbulo superior e inferior izquierdo. Grandes vasos mediastínicos de trayecto y calibre conservado. No se observa linfonodo aumentado de tamaño. Corazón de tamaño normal. Superficies pleurales y pericárdicas sin alteraciones. No se observa derrame pleural. Esqueleto torácico sin lesiones. Pequeño nódulo calcificado menor de 3 cm en porción apical izquierda.
Impresión: Pequeños nódulos pulmonares de naturaleza indeterminada.